Tomografía computada de tórax

Hallazgos:
Examen técnicamente limitado por condiciones del paciente. Extenso derrame pleural bilateral, mayor a derecha. Colapso global y condensación del lobulo inferior derecho, posiblemente por atelectasia pasiva secundaria al derrame. Imágenes de engrosamiento pleural bilaterales, con algunas calcificaciones. El bronquio fuente derecho y bronquio intermedio se observan parcialmente colapsados, posiblemente secundario al derrame pleural. Grandes vasos mediastínicos de trayecto y calibre normal. Abundantes placas calcificadas en las paredes aorticas. La evaluacion de los campos pulmonares esta limitada por limitantes técnicas. No se observa linfonodos mediastínicos aumentados de tamaño. Corazón de tamaño normal. Calcificaciones en arterias coronarias

Impresión diagnóstica:
Derrame pleural bilateral. Placas pleurales calcificados bilaterales, posiblemente secundarias a exposicion a asbestos.